TC de tórax
Hallazgos: Arbol tráqueo bronquial principal permeable. Pulmones adecuadamente insuflados, no se observan imágenes de condensación. Se observa un nódulo calcificado de 3 mm en el lóbulo inferior derecho. Nódulo de 3 mm en el segmento apical del LSD. Superficies pleurales y pericardios sin alteraciones. Corazón de tamaño normal. Grandes vasos mediastínicos de trayecto y calibre normal. Calcificaciones en el arco aórtico y en ramas de la arteria coronaria izquierda. El tronco de la arteria pulmonar mide 25 mm., la aorta ascendente 32 mm y la aorta descendente 28 mm. No se observan linfonodos mediastínicos aumentados de tamaño. Esqueleto torácico sin lesiones.
Impresión: Nódulo pulmonar LSD de naturaleza indeterminada. Placas de ateroma calcificadas en el arco aórtico y en ramas de la coronaria izquierda.